Informe de TC de tórax
Antecedentes: Control nódulos pulmonares en vidrio esmerilado. Se compara con examen del 26.08.2019.
Descripción de hallazgos: Los numerosos nódulos pulmonares subsolidos en control no presentan cambios significativos con respecto a último control del 26.08.2019. Pequeño nodulo solido de 3 mm en el LID, sin cambios (imagen 210). No se han sumado nuevo nódulos pulmonares. Vía aérea principal permeable. No se observa linfonodos mediastínicos aumentados de tamaño. Grandes vasos mediastínicos de trayecto y calibre normales. Escasas placas calcificadas en las paredes aórticas. Corazón de tamaño normal. Pericardio fino. Pequeña hernia hiatal. Superficie pleural lisa. Nodulo tiroideo derecho sin cambios.
Impresión diagnóstica: Nódulos pulmonares subsolidos estables en tamaño y densidad.